Tomografía computada de tórax

Descripción de hallazgos:
Tráquea y bronquios principales permeables, con impactaciones mucosas en bronquio lobar inferior izquierdo y bronquios subsegmentarios de los lóbulos inferiores. Engrosamiento bronquial de predominio en lóbulos inferiores. Ha aumentado la condensación en el lóbulo inferior derecho, con aumento del componente líquido en la excavación. El quiste aéreo del segmento posterior ahora presenta contenido líquido. Los nódulos centrolobulillares han aumentado en número y tamaño conformando focos de relleno alveolar confluentes en todos los lóbulos, con presencia de dos nódulos cavitados de 5 mm en el segmento posterior del LSD y de 16 mm en la língula. Ha aumentado de tamaño el foco de condensación del lóbulo inferior izquierdo, el cual se observa disminuido de volumen. Leve derrame pleural bilateral, mayor a izquierda. Enfisema pulmonar leve. Corazón de tamaño normal. Pericardio sin alteraciones. Grandes vasos mediastínicos de trayecto y calibre normal. Ateromatosis extensa de arco aórtico, vasos supraaórticos, coronarias y aorta descendente. Adenopatías paratraqueal derechas alta, bajas y subcarinal, sin cambios. Esqueleto óseo sin lesiones infiltrativas.

Impresión:
Focos de condensación multifocales que han aumentado en cuantía, asociado a colecciones hidroaéreas en el LID de menor tamaño y nódulos cavitados. Derrame pleural bilateral leve. Adenopatías mediastínicas de similar tamaño.